INFORME DE TC DE TÓRAX
HALLAZGOS: Examen técnicamente limitado por artefacto de movimiento. En estas condiciones: Se identifica buena opacificación de la arteria pulmonar y sus ramas. No se observan defectos de llene en el árbol arterial pulmonar compatibles con trombos. Tronco de la arteria pulmonar de 25 mm de diámetro. Corazón aumentado de tamaño, con relación VD/VI < 1. Grandes vasos mediastínicos sin alteraciones. No se observan linfonodos mediastínicos aumentados de tamaño. Mínimo derrame pleural bilateral. No se identifica derrame pericárdico. Árbol traqueo-bronquial principal permeable. Atelectasias subsegmentarias basales posteriores bilaterales y de segmento superior del LID. No se identifican imágenes de condensación ni nódulos mayores de 6 mm. Signos de enfisema centrolobulillar y paraseptal en ambos lóbulos superiores. Esqueleto torácico sin lesiones. Dispositivo de marcapaso bicameral en región pectoral izquierda, con cables con extremos distales en aurícula y ventrículo derechos, continuos.
IMPRESIÓN: Examen sin evidencias de tromboembolismo pulmonar. Cardiomegalia. Signos de enfisema pulmonar. Mínimo derrame pleural bilateral